Tomografía computada de tórax
Hallazgos: Las colecciones hemáticas intramusculares de los músculos pectorales han disminuido significativamente de tamaño y densidad, actualmente son laminares. No hay signos de sangrado activo. Árbol traqueo-bronquial principal permeable. Tubo endotraqueal en posición baja con extremo distal a 13 mm de la carina. Aislado enfisema centrolobulillar Reexpansión pulmonar del lóbulo inferior izquierdo, persisten atelectasias parciales de menor cuantía que en examen previo Ha disminuido de tamaño foco de condensación, asociado a opacidades en vidrio esmerilado, en el segmento superior del lóbulo inferior derecho. No hay opacidades pulmonares nuevas. Leve derrame pleural derecho, de mayor cuantía respecto a examen previo. Disminución del derrame pleural izquierdo, actualmente láminar. Catéter de drenaje multipropósito pleural, extremo distal en base izquierda No se observa derrame pericárdico. Corazón aumentado de tamaño a expensas de las cámaras cardíacas derechas, con relación VD/VI > 1. Grandes vasos mediastínicos de trayecto normal. Dilatación del tronco de arteria pulmonar, actualmente de 35 mm de diámetro transverso. Ateromatosis parcialmente calcificada aorto-coronaria. No se observan linfonodos mediastínicos ni hiliares aumentados de tamaño. Catéter venoso yugular derecho con extremo distal en vena cava superior e íleon. Catéter venoso yugular izquierdo con extremo distal insinuado en vena cava superior. Sonda enteral con extremo distal infradiafragmático. Edema generalizado del tejido celular subcutáneo y tejido adiposo visceral.
Impresión: Disminución de tamaño de las colecciones hemáticas intramusculares pectorales. Resolución parcial de condensación del lóbulo inferior derecho. Derrame pleural bilateral, leve a derecha y laminar a izquierda. Atelectasia del lóbulo inferior izquierdo. Signos de hipertensión pulmonar. Cardiomegalia global.